Tomografía computada de tórax

Hallazgos:
Árbol tráqueo-bronquial principal permeable. Grandes vasos mediastínicos de trayecto y calibre normal. Aorta con calcificaciones parietales. Pulmones bien insuflados, sin sombras de condensación ni nódulos. Escasas imágenes de enfisema paraseptal en los lobulos superiores. Escasas imágenes de fibrosis cortical en ambos lobulos inferiores. No se observa derrame pleural. No se observa linfonodos mediastínicos aumentados de tamaño. Corazón de tamaño normal. La menor distancia entre la superficie anterior de las camaras cardiacas y la pared posterior del cuerpo esternal es de 1,8 cm.